Informe de TC de tórax

Hallazgos:
Vía aérea principal permeable, con algunas secreciones en el lumen de la tráquea. No se observa focos de condensación. Atelectasias subsegmentarias bibasales. No se identifica nódulos pulmonares sospechosos. Superficies pleurales lisas. No se observa derrame pleural. Grandes vasos mediastínicos permeables y de calibre normal. Corazón de tamaño normal. No se observa derrame pericárdico. Linfonodos mediastínicos de tamaño normal. Esqueleto torácico sin lesiones infiltrativas. Secuelas de fracturas en arcos costales anteriores derechos.

Impresión:
Sin hallazgos significativos.